Tomografía computada de tórax

Hallazgos:
Examen técnicamente adecuado, con buena opacificación de la arteria pulmonar y sus ramas. Defecto de llene parcial en rama subsegmentaria del segmento lateral del lóbulo medio, compatible con trombo agudo. El tronco de la arteria pulmonar mide 34 mm de diámetro. Las paredes ventriculares se observan engrosadas (puediera corresponder a adquisición en sístole) Aorta de trayecto y calibre normal. Adenopatías paratraqueales superiores e inferiores derechas y subcarinales, sin variaciones. Derrame pleural laminar derecho y pericárdico leve, de similar cuantía. Árbol traqueo-bronquial principal permeable. Se mantienen de similar extensión y densidad los focos de condensación bilaterales, rodeados por opacidades en vidrio esmerilado, con bronquiectasias cilíndricas y distorsión de la arquitectura. Granulomas calcificados bilaterales, benignos, sin cambios. Esqueleto torácico sin lesiones de aspecto agresivo.

Impresión diagnóstica:
Tromboembolia pulmonar de aspecto agudo subsegmentario derecho, Dilatación del tronco de la arteria pulmonar. Similar extensión y densidad de la neumonía multifocal bilateral con signos de organización. Derrame pleural laminar derecho y pericárdico leve, sin cambios. El resto del estudio no presenta variaciones significativas.